Informe de TC de tórax
Descripción de hallazgos: Raíz aórtica de morfología tricúspide y de calibre límite normal, presenta leve engrosamiento de sus velos, sin calcificaciones. Aorta dilatada en su porción ascendente. Resto de la aorta torácica de calibre normal. No se identifican flaps de disección, imágenes de hematomas intra murales ni placas ulceradas. Leve moderada ateromatosis hipodensa, con algunas pequeñas calcificaciones parietales en el arco y aorta descendente. Segmento Medida (mm) Anillo valvular aórtico 25 x 30 Porción sinusal 36 Unión sino-tubular 31 Aorta ascendente proximal 40 Aorta ascendente distal 34 Arco aórtico transverso 29 Arco aórtico distal 23 Istmo 21 Aorta descendente 22 Aorta a nivel del diafragma 21 Tronco de la arteria pulmonar de 27 mm de diámetro. Arteria bronquial derecha dilatada, no logrando identificar satisfactoriamente su origen, pudiera ser rama de la arteria subclavia o vertebral derechas. Corazón aumentado de tamaño, con dilatación de cámaras izquierdas e hipertrofia ventricular izquierda. El VI en cuatro tamaño presenta un diámetro diastólico de 70 mm y sistólico de 56 mm. La pared septal mide 17 mm y la pared lateral 11 mm. Dilatación severa de aurícula izquierda, que mide 38 cm². VD y aurícula derecha de tamaño conservados. Calcificaciones en vasos coronarios. Linfonodos mediastínicos menores de 10 mm. Superficies pleurales y pericardio sin alteraciones. Árbol traqueo-bronquial principal permeable. Pulmones sin imágenes de condensación ni nódulos sospechosos. Nódulos izquierdos con patrón de calcificación benigna. Bandas atelectásicas en segmento ápico posterior del lóbulo superior izquierdo, con disminución de volumen y algunas calcificaciones, de aspecto cicatricial. Esqueleto torácico sin lesiones agresivas En segmentos visibles del abdomen se identifica un pequeño cálculo renal derecho de 3 mm y una lesión hipodensa de aspecto quístico.
Impresión diagnóstica: Ateromatosis aortocoronaria y dilatación de la aorta ascendente proximal. Dilatación e hipertrofia ventricular izquierda. Severa dilatación auricular izquierda. Dilataciones bronquiales derechas. Nefrolitiasis y quiste renal derecho aspecto simple.